Informe de TC de tórax
Descripción de hallazgos: Tráquea y bronquios principales permeables. No se observa foco de condensación. No se identifican nódulos sospechosos. Pleura y pericardio sin alteraciones. Corazón de tamaño normal. Grandes vasos mediastínicos de calibre y trayecto normal. No se identifican linfonodos mediastínicos e hiliares mayores a 10 mm. Sin lesiones óseas destructivas. Catéter venoso central con reservorio en hemitórax superior izquierdo y extremo distal en vena cava superior.
Impresión: Examen sin evidencias de diseminación en el tórax.